TOMOGRAFÍA COMPUTADA DE TÓRAX

ANTECEDENTES:
Neoplasia espinocelular del tercio medio del esófago.

HALLAZGOS:
Tráquea y bronquios permeables. Parénquima pulmonar sin focos de condensación o nódulos sospechosos. Quiste del espacio aéreo aislado en el lóbulo inferior izquierdo. Superficies pleurales normales. Aorta torácica y arteria pulmonar de calibre conservado. La pared de la aorta descendente de morfología conservada. Corazón de tamaño normal. Engrosamiento irregular de la pared del esófago en la mitad inferior de hasta 7 mm a la altura de la aurícula izquierda. La pared esofágica en su contorno externo bien delimitado y no se observan signos sugerentes de invasión de estructuras adyacentes. Linfonodos periesofágicos de tamaño normal. El resto de linfonodos mediastínicos no presentan alteraciones de su tamaño. Estructura ósea sin lesiones. Cambios quirúrgicos en la mama izquierda. Lesión nodular posiblemente quística de 15 mm.

IMPRESIÓN:
Engrosamiento irregular de la pared del esófago concordante con el antecedente clínico.